TC de tórax
Hallazgos: Árbol traqueo-bronquial principal permeable, de calibre conservado. Pulmones adecuadamente insuflados no se observan imágenes de condensación. Pequeño nódulo periférico de 3 mm, en el segmento apical del lóbulo superior derecho (imagen 53) Superficies pleurales y pericardio sin alteraciones Grandes vasos mediastínicos de trayecto y calibre normales. Linfonodos mediastínicos aumentados de tamaño, de hasta 9 mm en la región subaortica. En la región mamaria izquierda se observa un masa nodular de aspecto neoplasico, de contornos lobulados, mide 23 x 26 mm, asociado a adenopatías axilares ipsilaterales de hasta 19 mm en su eje mayor Esqueleto torácico sin lesiones traumáticas ni infiltrativas.
Impresión diagnóstica: Masa mamaria izquierda de aspecto neoplásico, asociado a adenopatías axilares ipsilaterales Estudio sin evidencias de diseminación torácica secundaria